TC DE TÓRAX

DESCRIPCIÓN DE HALLAZGOS:
Árbol tráqueo-bronquial principal permeable. Ascenso del hemidiafragma derecho. No se observa focos de condensación. Atelectasia parcial de la língula, sin cambios. Persiste nódulo pulmonar sólido de 7 mm, en el lóbulo inferior derecho (imagen 140)), con calcificaciones en su interior, asociado a bandas parenquimatosas, de aspecto cicatricial, sin cambios significativos. Pequeño nódulo de 2 mm en el segmento apical del lóbulo superior derecho, sin cambios (imagen 41). No se observa derrame pleural. Grandes vasos mediastínicos de trayecto y calibre conservado. Placas de ateroma en aorta torácica, vasos supraaórticos y arterias coronarias. Corazón de tamaño normal. Pericardio sin alteraciones. Linfonodos calcificados hiliares y mediastínicos, sin cambios. No se observa adenopatías mediastínicas. No se observa lesiones óseas traumáticas ni destructivas del esqueleto óseo torácico. Pequeña hernia hiatal por deslizamiento.

IMPRESIÓN:
Control de nódulo pulmonar derecho, sin cambios, posiblemente benigno. Atelectasia cicatricial de la língula. Ateromatosis aortocoronaria. Pequeña hernia hiatal.